DESCRIPCIÓN DE HALLAZGOS: El compromiso pulmonar multifocal impresiona de mayor cuantía en forma bilateral. El nódulo del lóbulo superior derecho mide 24 mm (anteriormente medía 18 mm). El nódulo del segmento superior del lóbulo inferior derecho mide 18 mm (anteriormente medía 13 mm). El nódulo del lóbulo inferior izquierdo mide 25 mm (anteriormente medía 25 mm). No se observan adenopatías mediastínicas. Grandes vasos mediastínicos de calibre conservado, permeables. Corazón levemente aumentado de tamaño.
IMPRESIÓN: Aumento del compromiso pulmonar multifocal y aumento de tamaño de los nódulos del pulmón derecho medidos en estudios previos. INFORME PACIENTE PROTOCOLO SEGÚN RECIST LESIONES TARGET Nº Órgano Subsitio Medidas (mm) 1 Pulmón LID (segmento superior) 18.4 2 Pulmón LSD 21.2 3 Pulmón LII 25.4 4 5 6 7 8 9 10 Sumatoria Total LESIONES NO TARGET Nº Órgano Subsitio 1 Pulmón Difuso Presente Ä LESIONES NUEVAS Nº Órgano Subsitio Medidas (mm) 1 2 3